INFORME DE TC DE TÓRAX

DESCRIPCIÓN DE HALLAZGOS:
Tráquea y bronquios permeables. Los pequeños nódulos pulmonares observados en estudio anterior no han variado de tamaño ni densidad. El mayor de ellos se ubica en el lóbulo medio y mide 6 mm. Pequeña imagen focal de aspecto fibroso en el lóbulo inferior derecho con dilatación bronquial, sin cambios. Grandes vasos de trayecto y calibre conservado. Placas calcificadas en la pared aórtica. Corazón de tamaño normal. Linfonodos mediastínicos e hiliares sin alteraciones. Nódulo tiroídeo izquierdo sin cambios.

IMPRESIÓN:
Nódulos pulmonares sin cambios al comparar con estudio previo.